INFORME DE TC DE TÓRAX
DESCRIPCIÓN DE HALLAZGOS: Cáncer de recto etapa IV, seguimiento. Se compara con examen del febrero de 2019. Hallazgos. Vía aérea principal permeable. No se observa focos de condensación. La mayoría de los nódulos pulmonares que se controlan ha disminuido de tamaño, algunos se han cavitado. Como ejemplo, un nódulo del segmento superior del lóbulo inferior derecho que medía 14 mm mide 9 mm (imagen 170), un nódulo del segmento basal medial del lóbulo inferior derecho que medía 12 mm mide 9 mm (imagen 176) y un nódulo de la língula que medía 10 mm mide 7 mm (imagen 167). No han aparecido otros nódulos. No se observa derrame pleural. Grandes vasos mediastínicos permeables. Pequeñas placas de ateroma calcificadas parietales aórticas. Reservorio de quimioterapia subcutáneo pectoral derecho, con extremo de catéter en vena cava superior. Corazón con dilatación aneurismática apical del VI por secuela infarto. No se observa derrame pericárdico. Stent en arteria DA. Linfonodos mediastínicos e hiliares de tamaño normal. Sin lesiones óseas de carácter destructivo. Leve acuñamiento del cuerpo vertebral T12.
IMPRESIÓN: Disminución de tamaño de los nódulos pulmonares bilaterales. Secuela de infarto apical del VI. Ateromatosis aórtica.